TC DE TÓRAX
DESCRIPCIÓN DE HALLAZGOS: Árbol tráqueo bronquial permeable. No se observan focos de condensación. No han aparecido nuevos nódulos, el nódulo sólido del segmento superior del LII mide 11 mm (imagen 112) no presenta cambios. El nódulo del segmento basal posterior del LID mide 3 mm (Imagen 175). Superficie pleural y pericardio sin alteraciones. Corazón de tamaño normal. Grandes vasos mediastínicos de calibre y trayecto normal. No se observan linfonodos mediastínicos mayores a 10 mm. Esqueleto óseo torácico sin lesiones traumáticas ni infiltrativas. Reservorio subcutáneo pectoral derecho con catéter con su extremo distal en aurícula derecha.
IMPRESIÓN: Nódulos pulmonares, sin cambios significativos de tamaño con respecto a control previo.